TC de tórax
Hallazgos: Examen técnicamente adecuado, con buena opacificación de la arteria pulmonar y sus ramas. No se observan defectos de llene en el árbol arterial pulmonar compatibles con trombos. Aumento de calibre de arteria pulmonar, mide hasta 32 mm. Cámaras cardiacas de tamaño conservado, con relación VD/VI < 1. Grandes vasos mediastínicos sin alteraciones. No se observan linfonodos mediastínicos aumentados de tamaño. Engrosamiento pleural bilateral con áreas hiperdensas, compatibles con pleurodesis. Leve a moderado derrame pericárdico. Árbol traqueo-bronquial principal permeable. Engrosamiento del intersticio axial y periférico, asociado a focos de atenuación en vidrio esmerilado con compromiso difuso bilateral, mayor hacia las bases, y algunos focos parchados de condensación periféricos, que impresionan en contexto de edema pulmonar, no pudiendo descartar una enfermedad pulmonar difusa subyacente. Hernias diafragmáticas posteriores bilaterales, con contenido de tejido adiposo. Esqueleto torácico sin lesiones traumáticas ni infiltrativas evidentes. Edema del tejido celular subcutáneo de forma difusa. Leve cantidad de líquido perihepático.
Impresión: Examen sin evidencias de tromboembolismo pulmonar. Signos de edema pulmonar. Aumento de calibre de arteria pulmonar que puede estar en contexto de hipertensión pulmonar. Engrosamiento pleural bilateral compatible con pleurodesis. Leve a moderado derrame pericárdico Hernias diafragmáticas posteriores bilaterales. Leve cantidad de líquido perihepático.